Descripción de hallazgos:
Tráquea y bronquios principales permeables. Grandes vasos de trayecto conservado. Placas de ateroma calcificado en aorta. El tronco de la arteria pulmonar mide 30 mm. Catéter de quimioterapia con extremo distal en vena cava superior. Dudoso defecto de llene en vena yugular derecha aparentemente en relación a un catéter a este nivel. Pulmones moderadamente insuflados. Áreas focales parcheadas, bilateral de aumento de la densidad en vidrio esmerilado de predominio en ambas bases, en língula y peribroncovascular del lóbulo superior derecho. Corazón aumentado de tamaño en forma global. No se observan linfonodos mediastínicos mayores a 10 mm. No se observa derrame pleural ni neumotórax.

Impresión:
Los hallazgos descritos a nivel del parénquima pulmonar son sospechosos de compromiso infeccioso. No se observan signos de diseminación secundaria. Leve aumento del diámetro de la arteria pulmonar. Cardiomegalia global.